TOMOGRAFÍA COMPUTADA DE TÓRAX
Antecedentes clínicos de Ca de colon, trombosis resistente a TACO, esplenectomizada. Se dispone de tomografía computada del 1 de septiembre del 2018 para comparar. Hallazgos. Leve enfisema pulmonar paraseptal. Vía aérea principal permeable. No se han agregado lesiones nodulares pulmonares ni áreas de condensación. Tenues opacidades en vidrio esmerilado subpleurales bibasales, que persisten en adquisición en prono y se acompañan de aisladas bronquiolectasias por tracción. No hay evidencias de derrame pleural. Corazón de tamaño normal. Calcificaciones en arterias coronarias. Arteria pulmonar de calibre conservado. Aorta calibre y trayecto normal, con placas de ateroma parcialmente calcificadas parietales. No se identifica adenopatías en mediastino. Catéter de quimioterapia yugular derecho con extremo distal en aurícula ipsilateral. No se han agregado lesiones óseas.
IMPRESIÓN DIAGNÓSTICA: Examen sin evidencias de diseminación al tórax. Mínimos cambios fibróticos pulmonares bibasales. Ateromatosis aortocoronaria.